TOMOGRAFÍA COMPUTADA DE TÓRAX
HALLAZGOS: Árbol traqueo bronquial principal permeable. Dos pequeños nódulos calcificados de 2 mm (imágenes 38 y 89) benignos. Cinco pequeños nódulos pulmonares izquierdos, el mayor de 4 mm en el segmento basal lateral del lóbulo inferior izquierdo (imágenes 48, 59, 72, 73, 91 y 92). No se observa derrame pleural. Grandes vasos mediastínicos de calibre y trayecto normal. La aorta ascendente mide 24 mm y el tronco de la arteria pulmonar mide 17 mm. Pequeño linfonodo hiliar derecho de 5 mm, inespecífico. Corazón de tamaño normal. Esqueleto óseo torácico sin alteraciones. Esófago con contenido líquido en su interior, levemente distendido, asociado a engrosamiento parietal asimétrico de unión gastro esofágica, por extensión de engrosamiento parietal gástrico de aspecto neoplásico.
IMPRESIÓN: Pequeños nódulos pulmonares izquierdos, inespecíficos.